TC DE TÓRAX
HALLAZGOS: Árbol tráqueo-bronquial principal permeable. Grandes vasos mediastínicos de trayecto y calibre normal. Pulmones bien insuflados, sin sombras de condensación. Nódulo solido de 4 mm apical derecho. Nodulo solido de 2 mm en el segmento medial del lobulo medio. Nodulo solido de 3 mm en el segmento basal posterior del lobulo inferior izquierdo No se observa derrame pleural. No se observa linfonodos mediastínicos aumentados de tamaño. Corazón de tamaño normal.
IMPRESIÓN DIAGNÓSTICA: Pequeños nodulos pulmonares de naturaleza indeterminado.